Descripción de hallazgos:
Examen técnicamente adecuado, con opacificación apropiada de la arteria pulmonar y sus ramas. Defecto de llenado y dilatación de una rama subsegmentaria de la arteria para el segmento posterior del lóbulo superior derecho. Tronco de la arteria pulmonar de 28 mm de diámetro. Corazón levente aumentado de tamaño a expensas del ventrículo izquierdo, con relación VD/VI < 1. Aorta y vena cava superior de calibre normal. Ateromatosis no calcificada en el tronco arterial subclavio izquierdo. Catéter venoso de inserción periférica con extremo distal en vena cava superior. Árbol traqueo-bronquial principal permeable. Tubo traqueal con extremo distal a 39 mm de la carina. Pulmones con menor insuflación, con mayor condensación en las zonas gravitatorio dependientes y extensión del vidrio esmerilado a zonas anteriores no dependientes, con aparición además de signos de organización. Se ha agregado derrame pleural bilateral de leve cuantía, sin signos de loculación. Pericardio sin alteraciones. No se observan linfonodos mediastínicos aumentados de tamaño. Esqueleto torácico sin lesiones de aspecto agresivo.

Impresión:
Tromboembolismo pulmonar subsegmentario en el segmento posterior del lóbulo superior derecho. Progresión de neumonía multifocal, con signos de organización. Derrame pleural bilateral de leve cuantía. Ateromatosis supraórtica.